Tomografía computada de tórax
Descripción de hallazgos: Vía aérea permeable. Tubo endotraqueal a 21 mm de la carina. A nivel del bronquio principal derecho se observa una imagen nodular en la pared posterior sugerente de secreciones. Focos de condensación y atelectasia posteriores en lóbulos inferiores. Bandas atelectásicas del segmento inferior lingular y lóbulos superiores. Pequeña bula apical derecha de 14 mm. Leve derrame pleural bilateral. Grandes vasos mediastínicos de trayecto y calibre normal. Corazón de tamaño normal. No se observa derrame pericárdico. No se observa linfonodos mediastínicos aumentados de tamaño. Aumento de densidad de las partes blandas cervicales anteriores, inespecífico. Clips quirúrgicos en área paratraqueal superior derecha. Catéter venoso subclavio derecho en vena cava superior. Sonda enteral con extremo distal en antro gástrico. Catéter central derecho con extremo en vena cava superior. Esteatosis hepática difusa. Contenido denso vesicular, sugerente de barro biliar. Nódulo suprarrenal izquierdo de 11 mm.
Impresión: Focos de condensación y atelectasia en lóbulos inferiores. Leve derrame pleural bilateral.